Informe de TC de tórax
Hallazgos: Examen técnicamente adecuado, con suficiente contraste a nivel de arteria pulmonar y sus ramas segmentarias. No se detectan defectos de llene endovasculares en el árbol arterial pulmonar compatibles con trombos. Tronco de la arteria pulmonar mide 29 mm. Corazón de tamaño normal. La relación VD/VI es menor a 1. Superficie pericárdica sin alteraciones. Calcificaciones coronarias. Foco de condensación que compromete los segmentos superior y basales posterior y lateral de lóbulo inferior derecho. Atelectasias subsegmentarias en língula y lóbulo inferior izquierdo. Pequeño nódulo de 4 mm en segmento anterior del LSD (imagen 142). No se visualiza derrame pleural. Restantes vasos mediastínicos de calibre y trayectos normales. Paredes aórticas con algunas calcificaciones. No se observan linfonodos mediastínicos de más de 10 mm de diámetro menor. Linfonodos hiliares derechos de hasta 11 mm. Esqueleto torácico sin lesiones destructivas. Cambios degenerativos en vértebras de segmentos torácicos. Nódulo sólido retroperitoneal izquierdo, adyacente al aspecto medial del polo superior del riñón izquierdo, de aproximadamente 35 mm en su eje mayor, con calcificaciones puntiformes en su espesor, que presenta un plano de clivaje adiposo con el riñón y la glándula suprarrenal adyacentes.
Impresión: Examen sin evidencias de tromboembolismo pulmonar. Foco de condensación del lóbulo inferior derecho, compatible con neumonia. Adenopatías hiliares derechas, que pueden ser de origen reactivo. Nódulo sólido retroperitoneal izquierdo de naturaleza indeterminada. Se sugiere complementar estudio con TC de abdomen y pelvis con contraste.